TC DE TÓRAX

DESCRIPCIÓN DE HALLAZGOS:
Árbol tráqueo-bronquial principal permeable. Parénquima pulmonar sin imágenes de condensación ni nódulos pulmonares mayores a 4 mm. Signos de segmentectomía en el lóbulo inferior izquierdo, asociado a bandas atelectásicas cicatriciales. Pleura y pericardio sin alteraciones. Corazón de tamaño normal. Grandes vasos mediastínicos de trayecto y calibre normal. Tronco de la arteria pulmonar mide 23 mm. Incipiente ateromatosis cálcica en aorta infradiafragmática. No se identifica linfonodos mediastínicos aumentados de tamaño. Nódulos tiroideos hipodenso derecho, sin cambios significativos. Cambios degenerativos multisegmentarios de columna dorsal. Focos osteblásticos en esqueleto torácico y en articulaciones glenohumerales, sin cambios significativos.

IMPRESIÓN:
Examen sin cambios significativos.